Tomografía computada de tórax
Descripción de hallazgos: Tráquea y bronquios principales permeable y de calibre normal. En ambos lóbulos inferior se observan focos de condensación algunos de ellos de distribución peribronquial y otros en situación periférica, inespecíficos. No se observan signos de compromiso intesticial. En el mediastino los grandes vasos tienen configuración y calibre normal. No se observa linfonodos hiliares o mediastínicos aumentados de tamaño.
Impresión: Foco de condensación pulmonar bilateral.